Tomografía computada de tórax

Antecedentes:
Cáncer gástrico corporal. No se cuenta con exámenes previos.

Hallazgos:
Vía aérea principal permeable. No se observa focos de condensación ni nódulos mayores de 5 mm. Pequeño nódulo calcificado en lóbulo superior derecho, benigno. Imágenes reticulares y micronodulares pulmonares bilaterales periféricas, con algunas bandas parenquimatosas y aisladas bronquiolectasias por tracción, de predominio basal, con respeto subpleural. Algunos micronódulos basales especialmente a izquierda presentan leve calcificación. No se observa panalización. Grandes vasos mediastínicos permeables y de calibre conservado. Escasas placas de ateroma parcialmente calcificadas aórticas. Corazón con leve dilatación de las cámaras derechas. Calcificación en el plano valvular aórtico. No se observa derrame pericárdico. Superficie pleural lisa, sin derrame. Dos pequeños nódulos tiroideos hipodensos a izquierda. No se observa linfonodos mediastínicos mayores de 10 mm. Esófago dilatado, con contenido líquido. Esqueleto torácico sin lesiones infiltrativas.

Impresión:
Sin evidencias de diseminación secundaria intratorácica. Signos de enfermedad pulmonar difusa con fibrosis, con patrón indeterminado. Ateromatosis aórtica. Leve dilatación de cámaras cardíacas derechas.